Tomografía computada de tórax

Hallazgos:
Árbol traqueo-bronquial principal permeable. Foco de atenuación en vidrio esmerilado, mal definida, en el segmento basal posterior del lóbulo inferior izquierdo, inespecífica. No se observan nódulos sospechosos. Superficies pleurales y pericardio sin alteraciones. Corazón de tamaño normal. Grandes vasos mediastínicos de trayecto y calibre normales. Ateromatosis cálcica del arco aórtico. No se observa linfonodos mediastínicos aumentados de tamaño. Nódulos tiroideos bilaterales de hasta 10 mm. Esqueleto torácico sin lesiones traumáticas ni destructivas. Pequeño foco de enostosis en el arco lateral de la séptima costilla derecha.

Impresión diagnóstica:
Examen sin evidencia de diseminación intratorácica. Foco de atenuación en vidrio esmerilado en el LII, de aspecto inespecífico Ateromatosis cálcica de la aorta. Nódulos tiroideos.